TC de tórax
Hallazgos: Tráquea permeable. Numerosos nódulos parenquimatosos pulmonares, algunos cavitados, el de mayor tamaño corresponde a una lesión central endobronquial del LID, de 43 mm (imagen 110) . Otro nódulo en LSD persiste de de 19 mm (imagen 64). Estos nódulos descritos no presentan cambios respecto al estudio previo y no se han agregado nuevos nódulos ni signos de linfagitis. No se observan imágenes de condensación. Superficies pleurales y pericardio sin alteraciones. Corazón de tamaño normal. Grandes vasos mediastínicos de calibre y trayecto conservado. Vena cava superior desplazada hacía anterior y disminuida de calibre por compresión extrínseca debido a la masa paratraqueal, si bien permanece permeable. Múltiples adenopatías confluentes con realce periférico y centro necrótico mediastínicas e hiliares, la de mayor tamaño mide 41 mm, paratraqueal derecha (imagen 56), sin cambios significativos respecto al examen anterior. Esqueleto torácico sin evidencias de lesión destructiva.
Impresión diagnóstica: Control de neoplasia diseminada que muestra estabilidad de los nódulos pulmonares y masas de adenopatías mediastínicas. No se demostró lesiones nuevas.